Informe de TC de tórax
Hallazgos: Derrame pleural bilateral, de gran cuantía. En el lóbulo superior derecho se observa un pequeño foco de atenuación en vidrio esmerilado. Imágenes compatibles con atelectasia pasiva en ambos lóbulos inferiores, en las zonas adyacentes a los derrames pleurales. Los vasos mediastínicos no presentan alteraciones. No se observan linfonodos mediastínicos aumentados de tamaño. Cámaras cardíacas de tamaño dentro de rangos normales. No se observa derrame pericárdico. Sonda nasogástrica avanzada hasta abdomen. Línea venosa en vena cava superior.